INFORME DE TC DE TÓRAX

HALLAZGOS:
Examen técnicamente limitado por artefacto de movimiento respiratorio y adquisición en espiración. Árbol traqueo-bronquial principal permeable. Enfisema paraseptal bilateral leve, sin cambios Tenues opacidades reticulares perifericas y bibasales, sin cambios. Foco de relleno alveolar en el segmento medial del LM, con algunas imágenes de vidrio esmerilado en su periferia. Opacidades en vidrio esmerilado de distribución en parche, de predominio central, asociadas a discreto engrosamiento intersticial. Atelectasia parcial de los lóbulos inferiores. Persisten nódulos pulmonares bilaterales y nódulo calcificado sugerente de broncocele en el lóbulo inferior derecho, sin cambios. Derrame pleural bilateral, de densidad liquida, no tabicado, de mayor cuantía a derecha. Calcificación pleural gruesa apical derecha, sin cambios. Corazón aumentado de tamaño a expensas de las cavidades auriculares. Calcificaciones gruesas en la válvula aortica y anillo mitral. Pericardio fino. Grandes vasos mediastínicos de trayecto conservados. Dilatación de la aorta ascendente y aneurisma sacular del arco aórtico sin cambios. Extensas placas de ateroma calcificadas que se extienden hasta el origen de la arteria mesentérica superior, sin cambios. Ateromatosis coronaria. No se observan linfonodos mediastínicos aumentados de tamaño. Nódulo sólido axilar derecho, también sin cambios. Pequeña hernia hiatal por deslizamiento

IMPRESIÓN:
Foco de condensación del lóbulo medio. Derrame pleural bilateral de mayor cuantía a derecha. Algunos signos de edema pulmonar intersticial Resto del examen sin cambios significativos